TC de tórax
Descripción de hallazgos: Contraste subóptimo de la arteria pulmonar y sus ramas por condiciones del paciente. Persisten similares los trombos segmentarios bilaterales ya conocidos. No se han agregado nuevos trombos significativos en ramas centrales ni segmentarias evaluables. Dilatación de la arteria pulmonar de hasta 42 mm y del VD, sin cambios. No se observa derrame pericárdico. Cánula traqueal a 50 mm de la carina, con secreciones por sobre el balón. Persiste el engrosamiento liso de los septos de predominio en lóbulos superiores y densidades en vidrio esmerilado perihiliares de aspecto congestivo. El foco de condensación del lóbulo superior derecho de leve menor tamaño y ya no presenta contenido líquido aéreo evidente. También han disminuido los pequeños nódulos y focos de relleno adyacentes a dicha lesión. Los focos de condensación del lóbulo medio y los pequeños nódulos pulmonares mal definidos en el segmento posterior del lóbulo superior derecho se mantienen estables. Atelectasia completa del lóbulo inferior derecho y parcial del lóbulo inferior izquierdo, similares. Ocupación por contenido endoluminal en bronquios segmentarios basales del lóbulo inferior derecho. Leve aumento del derrame pleural bilateral moderado, mayor a derecha. Vías venosas en vena cava superior. Adenopatías paratraqueales e hiliares derechas de hasta 11 mm y subcarinales de hasta 16 mm. Resto del examen sin nuevos hallazgos.
Impresión: Control de tromboembolismo pulmonar bilateral, que no ha variado significativamente en este estudio limitado. Persisten los signos de congestión pulmonar. Aumento del derrame pleural bilateral. Foco de condensación del LSD de menor de tamaño. Focos de condensación del lóbulo medio y nódulos en lóbulo superior derecho estables. Similar compromiso atelectásico de lóbulos inferiores.